Tomografía computada de tórax
Descripción de hallazgos: Vía aérea principal permeable. Persiste similar cuantía el derrame pleural izquierdo moderado, sin signos de loculación, con atelectasia lobar inferior asociada. Atelectasia en banda basal derecha. Leve disminución de las densidades centrolobulillares en lóbulo superior derecho. Corazón y vasos del mediastino sin cambios. Sonda enteral avanzada a abdomen. El resto del examen sin cambios significativos.